TC de tórax
Hallazgos: Tráquea y bronquios permeables. Disminución de tamaño de la mayoría de los focos de condensación nodulares. P.ej. la lesión nodular de mayor tamaño de la periferia del lóbulo superior izquierdo actualmente mide 15 mm (antes 19 mm). También han disminuido las opacidades en vidrio esmerilado. No se han agregado nuevos focos de condensación. Persiste el engrosamiento septal bilateral y las bandas atelectásica bilaterales. Se ha retirado el catéter de drenaje pleural basal izquierdo. Prácticamente se ha resuelto el derrame pleural en forma bilateral. En este estudio ya no es visible el trombo periférico entre el tronco venoso braquiocefálico derecho y la vena cava. Corazón normal. No se observa derrame pericárdico significativo. Linfonodo mediastínicos sin cambios. Sonda lateral con extremo distal en abdomen. Esqueleto torácico sin lesiones agresivas.
Impresión: Disminución de tamaño de los focos de condensación nodulares y opacidades en vidrio esmerilado bilaterales. Ya no se identifica el trombo periférico en el tronco venoso braquiocefálico derecho. Resto del estudio sin nuevos hallazgos.